Informe de TC de tórax

Hallazgos:
Vía aérea principal permeable. No se observa focos de condensación ni derrame pleural. Tampoco nódulos pulmonares. Grandes vasos mediastínicos de calibre normal. Calcificaciones parietales aórticas. No se observaron adenopatías según criterio tamaño. Corazón de tamaño normal. Calcificaciones en arterias coronarias. Acuñamiento del cuerpo vertebral T12, de aspecto degenerativo. No se observan lesiones óseas infiltrativas. Signos de daño hepático crónico, con esplenomegalia y leve cantidad de líquido peritoneal perihepático. Nódulo hipodenso renal derecho de aspecto quístico. Leve aumento de densidad del tejido adiposo peripancreático y de la raíz del mesenterio.

Impresión:
Sin evidencias de diseminación torácica. Ateromatosis aortocoronaria. Fractura vertebral de T12.